Antecedentes clínicos:
Miastenia gravis. Obs timoma.

Descripción de hallazgos:
Tráquea y bronquios permeables, de calibre normal. Parénquima pulmonar sin focos de condensación ni nódulos sospechosos. No se observa derrame pleural. Grandes vasos de trayecto y calibre normal. Corazón de tamaño normal. Placas de calcio en la pared aórtica. No se observan linfonodos hiliares o mediastínicos aumentados de tamaño. No se observa aumento de tamaño del timo. Espondilosis dorsal.

Impresión:
Examen sin evidencias de aumento de tamaño del timo.